HALLAZGOS: Tráquea y bronquios principales permeables. Bandas parenquimatosas de aspecto cicatricial en el lóbulo superior derecho y en el segmento superior del lóbulo inferior derecho, asociadas a bronquiectasias y signos de disminución de volumen, similares al estudio previo. Destaca una opacidad pulmonar focal sólida de 18 x 11 mm de bordes espiculados en relación a los cambios cicatriciales del lóbulo inferior derecho (imagen 105). No se observa focos de condensación. En el segmento apicoposterior del lóbulo superior izquierdo se observa un pequeño nódulo sólido de 3 mm (imagen 76), sin cambios. Pequeños nódulos calcificados izquierdos, benignos. Leve enfisema centroacinar de predominio en lóbulo superior izquierdo. Engrosamiento pleural apical derecho, de aspecto residual. No se observa derrame. Superficie pericárdica sin alteraciones. Corazón de tamaño normal. Calcificaciones en arterias coronarias. Grandes vasos mediastínicos de calibre y trayecto normales, con placas de ateromas parcialmente calcificadas aórticas, destaca una placa hipodensa en línea aspecto vulnerable en el arco aórtico. Defecto de llene y dilatación en rama de la arteria pulmonar para el segmento basal posterior del lóbulo inferior derecho compatible con trombo. Otros defectos hipodensos similares en ramas segmentarias basales posterior y lateral del lóbulo inferior izquierdo. No se observa linfonodos mediastínicos ni hiliares aumentados de tamaño. Esqueleto torácico sin lesiones traumáticas ni infiltrativas evidentes. Nódulo bien delimitado con densidad de tejido adiposo en el músculo deltoides izquierdo, posiblemente lipoma. Nódulo hipodenso de 9 mm en el lóbulo tiroideo izquierdo. Reservorio de quimioterapia en la región pectoral derecha y catéter con extremo distal en vena cava superior.
IMPRESIÓN: Control de cáncer de colon, sin evidencia de diseminación torácica. Tromboembolismo pulmonar segmentario bilateral de aspecto agudo, sin signos de sobrecarga ventricular derecha. Cambios de aspecto secuelar pulmonares derechos. Opacidad pulmonar focal del lóbulo inferior derecho, inespecífica. Se sugiere controlar. Leve enfisema pulmonar. Ateromatosis aortocoronaria. Nódulo tiroideo izquierdo.